DESCRIPCIÓN DE HALLAZGOS: Árbol tráqueo-bronquial principal permeable. Presenta 2 divertículos en traquea distal de 2 mm de diámetro, secreción mucosa en traquea distal y bronquio fuente derecho. Grandes vasos mediastínicos de trayecto y calibre normal. Pulmones bien insuflados, sin sombras de condensación. Presenta opacidades reticulares periféricas de predominio apical en ambos campos pulmonares, asociado a algunas zonas de disminución de la densidad que le dan aspecto en mosaico. Nódulo de 7 mm ubicado en segmento anterior del lóbulo superior derecho. Nódulo de 3 mm ubicado en segmento lateral del lóbulo medio. No se observa derrame pleural. No se observan linfonodos mediastínicos aumentados de tamaño. Corazón de tamaño normal. Ateromatosis cálcica de la aorta y de las de arterias coronarias. Incidentalmente se observa a nivel abdominal ascitis y dos imágenes calcificadas en vesícula biliar compatibles con cálculos. Cambios de aspecto degenerativo en columna dorsal. Tiroides de estructura difusamente heterogénea.
IMPRESIÓN: Hallazgos compatibles con enfermedad pulmonar intersticial sin características de UIP. En el diagnóstico diferencial considerar neumonitis por hipersensibilidad Pequeños nódulos pulmonares de naturaleza indeterminada. Ateromatosis aortica y de arterias coronarias. Ascitis. Colelitiasis.